TOMOGRAFÍA COMPUTADA DE TÓRAX

DESCRIPCIÓN DE HALLAZGOS:
Árbol traqueo-bronquial principal permeable. Pulmones adecuadamente insuflados, sin imágenes de condensación ni nódulos mayores de 5 mm. Finas bandas atelectásicas de la língula. Superficies pleurales y pericardio sin alteraciones. Corazón de tamaño normal. Grandes vasos mediastínicos de trayecto y calibre normales. Adenopatía hiliar derecha de 7 mm. No se observa linfonodos mediastínicos aumentados de tamaño. Cambios degenerativos de la columna dorsal. No se observa lesiones óseas destructivas.

IMPRESIÓN DIAGNÓSTICA:
Sin evidencia de neoplasia intratorácica. Pequeña adenopatía hiliar derecha, inespecífica.